Informe de TC de tórax

Hallazgos:
Árbol traqueobronquial principal permeable. Bronquiectasias cilíndricas en ambos lóbulos inferiores. Pulmones poco insuflados, presenta alteración intersticial caracterizada por opacidad reticulares de predominio basal y periférico, sin panalización. Respecto a estudio previo dicho compromiso difuso ha aumentado su extensión. Nódulos pulmonares sólidos de hasta 7 mm en el pulmón derecho (imagen 55, 73, 97, 127, 160, 176, 208) que no muestran cambios significativos respecto a tomografía previa. Vía venosa derecha con extremo en vena cava superior. Corazón y vasos mediastínicos de calibre y trayecto normal, moderada calcificación aórtica. No observo alteración de la pleura, ni el pericardio.

Impresión:
Múltiples nódulos pulmonares de naturaleza indeterminada, que permanecen estables. Enfermedad pulmonar intersticial, sin caracteres de especificidad, que muestra progresión con respecto a estudio previo.